Tomografía computada de tórax
Hallazgos: El árbol tráqueo bronquial principal se observa permeable. Insuflación pulmonar adecuada. Persisten los nódulos del lóbulo superior derecho se identifica tres nódulos, uno en el segmento anterior de 6 mm. de diámetro, otro en el segmento posterior de 7 mm. de diámetro y el tercero en el segmento apical de 3 mm. de diámetro. Además de otro en el segmento basal posterior del lóbulo inferior derecho se identifica otro nódulo de 4 mm de diámetro. Ha aparecido un nódulo pulmonar de 4 mm en el segmento lateral del lóbulo medio. No se observan linfonodos mediastínicos aumentados de tamaño. Corazón de tamaño normal. Las estructuras vasculares mediastínica no presentan alteraciones.
Impresión diagnóstica: Control de nódulos pulmonares sin variaciones respecto a control previo. Resto del examen sin variaciones.